Informe de TC de tórax
Descripción de hallazgos: Tráquea y bronquios principales permeables. Como variante anatómica presenta una cisura accesoria en el lóbulo superior izquierdo. Nódulo pulmonar sólido, de bordes lisos, que mide 5 mm, localizado en el segmento basal posterior del lóbulo inferior derecho. (Imagen 216). Otro nódulo poco definido de 4 mm en el segmento anterior del lóbulo superior izquierdo (Imagen 113). No se observan focos de condensación. Bandas parenquimatosas retráctiles en el segmento apical del lóbulo superior derecho. No se observa derrame pleural. Pericardio sin alteraciones. Corazón de tamaño normal. Grandes vasos mediastínicos de calibre conservado. Ateromatosis aórtica parcialmente calcificada. No se identifican linfonodos mediastínicos mayores a 10 mm. No se observan lesiones óseas traumáticas o destructivas. Hernia diafragmática posterior derecha y pequeña hernia de la línea media supraumbilical, ambas con contenido adiposo.
Impresión: Ateromatosis aórtica. Cambios de aspecto secuelar pulmonares apicales derechos.